Tomografía computada de tórax

Hallazgos:
En el mediastino anterior persiste un nódulo sólido con densidad homogénea de partes blandas, que mide aproximadamente 2 cm, bien delimitado, con respecto a estudio previo no presenta variaciones significativas. No se demostró adenopatías en mediastino. Vía aérea central permeable. Pulmones de volumen conservado, presentando opacidad reticular intralobulillar bilateral, de predominio periférico y basal asociado a bronquiolectasias por tracción, cambios que no muestran diferencias significativas al comparar con estudio previo y se asocian a leve enfisema. No se demostró nódulos o masas pulmonares. Aorta torácica de calibre normal con moderado ateroma parcialmente calcificado en el arco. Escasas imágenes de impactación mucosa bronquial. No se demostró lesiones óseas de tipo sospechoso, escasas calcificaciones pleurales en la región anterior del campo izquierdo, inespecíficas.

Impresión:
Sin evidencias de diseminación torácica. Nódulo del mediastino anterior compatible con timoma, estable. Enfermedad pulmonar difusa estable.